INFORME DE TC DE TÓRAX
DESCRIPCIÓN DE HALLAZGOS: Vía aérea con tubo traqueal visible. Derrame pleural bilateral mayor a derecha, con atelectasias pasivas bilateral de lóbulos inferiores. No se observan imágenes nodulares pulmonares Corazón de tamaño normal. Leve cantidad de líquido pericárdico. Grandes vasos mediastínicos de trayecto normales. El tronco de la arteria pulmonar mide 32 mm., y la aorta ascendente mide 36 mm. No se observan linfonodos mediastínicos mayores de 10 mm. Sonda enteral con su extremo distal visualizado en estómago. Catéter yugular derecho con su extremo distal a nivel de vena cava superior. Trombo parcialmente oclusivo en la vena yugular derecha en el sitio de ingreso del catéter. Esqueleto torácico sin lesiones destructivas. Hernia hiatal. Bocio leve.
IMPRESIÓN: Derrame pleural bilateral de mayor cuantía a derecha. Atelectasias pasivas bilaterales bibasales. Trombosis yugular derecha.